Tomografía computada de tórax

Hallazgos:
Arbol tráqueo-bronquial principal permeable. Pequeña imagen nodular de 4 mm en el segmento basal anterior del lóbulo inferior derecho (imagen 99), con algunas imágenes lucentes en su interior. Nódulo subpleural, ovalado en el LID de 6 mm. (Imagen 96). Extenso enfisema centrolobulillar en los lóbulos superiores. No se observan imágenes de condensación. Superficies pleurales y pericardio sin alteraciones. Corazón de tamaño normal. Grandes vasos mediastínicos de trayecto y calibre normales. La arteria pulmonar mide 26 mm. Calcificación leve de la válvula aórtica. Calcificaciones coronarias. No se observan linfonodos mediastínicos aumentados de tamaño. Esqueleto torácico sin alteraciones. Hernia hiatal que contiene tejido adiposo y parte del fundus gástrico.

Impresión:
Nódulos pulmonares de naturaleza indeterminada. Enfisema pulmonar. Hernia hiatal. Ateromatosis aorto coronaria.